Descripción de hallazgos: Tráquea y árbol bronquial principal de configuración normal. En el segmento apical del lóbulo superior derecho se identifican 2 opacidades ramificadas parcialmente calcificadas de 6 y 8 mm respectivamente. Existe otra opacidad ramificada de 7 mm de diámetro mayor ubicada en el segmento lingular inferior. No se identifican masas pulmonares. No hay signos de derrame pleural ni neumotórax. Aorta torácica, arteria pulmonar y troncos arteriales supraaórticos de configuración habitual. Linfonodos menores a 10 mm en espacio prevascular y pretraqueales. Corazón de tamaño normal, no hay evidencias de derrame pericárdico.
Impresión: Pequeñas opacidades en árbol en brote que impresionan corresponder a impactación mucosa de la vía aérea pequeña.